INFORME DE TC DE TÓRAX

DESCRIPCIÓN DE HALLAZGOS:
Árbol tráqueo-bronquial principal permeable. Grandes vasos mediastínicos de trayecto y calibre normal. Pulmones bien insuflados, sin imágenes de condensación ni nódulos. No se observa derrame pleural. Han disminuido significativamente de tamaño las adenopatías hiliares y mediastínicas al comparar con estudio previo. En este control son de tamaño normal. Corazón de tamaño normal.

IMPRESIÓN:
Examen sin hallazgos de compromiso parenquimatoso. Disminución de tamaño de adenopatías mediastínicos e hiliares respecto a examen del día 02/06/13.